Hallazgos:
Árbol traqueo-bronquial principal permeable. Leve ascenso del hemidiafragma derecho. No se observa imágenes de condensación. Tenue vidrio esmerilado medial en segmento apical del lóbulo superior derecho, inespecífico. Nódulos pulmonares bilaterales, el de mayor tamaño del lóbulo inferior izquierdo mide 6 mm, sin variación respecto a examen del 2012. Atelectasias subsegmentarias en lóbulo medio y língula. Superficies pleurales y pericardio sin alteraciones. Corazón de tamaño normal. Grandes vasos mediastínicos de trayecto y calibre normales. Ateromatosis calcificada aórtica. No se observa linfonodos mediastínicos aumentados de tamaño. Hernia hiatal por deslizamiento, con ascenso del fondo gástrico al tórax, asociada a dilatación esofágica, sin cambios respecto a estudio previo. Acentuados cambios degenerativos en columna vertebral, con signos de discopatía multisegmentaria. Esclerosis de los cuerpos vertebrales T9, T10 y L1, posiblemente en este mismo contexto. Deformidad, esclerosis y quistes subcondrales en articulaciones glenohumerales, más acentuado a derecha, con presencia calcificaciones en las partes blandas perihumerales, hallazgos no evidentes en examen de 2012.

Impresión:
Nódulos pulmonares bilaterales, sin variación respecto al estudio previo. Ateromatosis aortica. Hernia hiatal. Los hallazgos descritos a nivel glenohumerales pueden ser degenerativos o traducir artropatía inflamatoria. Se sugiere estudiar en forma dirigida.